Hallazgos:
Árbol tráqueo-bronquial principal permeable. Pulmones bien insuflados, sin imágenes de condensación. Pequeños nódulos calcificados de aspecto benigno en el lóbulo superior y medio derechos (imágenes 122 y 99). Pequeñas imágenes de impactación mucosa bronquial. Superficies pleurales y pericardio sin alteraciones. Corazón de tamaño normal. Grandes vasos mediastínicos de calibre y trayecto normales. No se observa linfonodos mediastínicos aumentados de tamaño. Cambios degenerativos de la columna dorsal. No se observan lesiones traumáticas ni infiltrativas evidentes.

Impresión:
Sin hallazgos de significado patológico actual.